Hallazgos: Arbol traqueo bronquial principal permeable. Moderado engrosamiento de las paredes bronquiales, difuso. En el parénquima pulmonar se ve múltiples opacidades centro lobulillares, algunas ramificadas. También existe leve enfisema de distribución para septal y algunos septos engrosados hacia los lóbulos superiores. Nódulo pulmonar no calcificado, de 5 mm en el segmento lateral del lóbulo medio. Derrame pleural bilateral, de leve cuantía, sin evidente realce de las hojas pleurales. En el mediastino se observa múltiples adenopatías para traqueales superiores, inferiores y subcarinales, miden hasta 11 mm, sin confluencia nodal. Aorta torácica de calibre normal. Placa ateromatosa mixta en la arteria subclavia izquierda que produce una estenosis crítica antes del origen de la arteria vertebral. Arteria pulmonar de calibre normal, permeable. Corazón de tamaño global conservado, imagen de un stent ubicado en al arteria descendente anterior. Derrame pericárdico leve.
Impresión diagnóstica: No observo signos de estenosis traqueal. La alteración difusa del parénquima pulmonar descrita, plantea como primera posibilidad un proceso infeccioso, parece menos probable una enfermedad pulmonar relacionada al tabaco. Leve enfisema pulmonar. Nódulo pulmonar del lóbulo medio de aspecto indeterminado. Derrame pleural bilateral. Adenopatías mediastínicas. Estenosis crítica de la arteria subclavia izquierda.